HALLAZGOS: Traquea y bronquios principales permeables, se observa interrupción de bronquio para segmentos basales izquierdo, asociado a tracto fibroso y ausencia de lóbulo inferior izquierdo, probablemente post quirúrgico. Pequeño foco de relleno alveolar en lóbulo medio. Campos pulmonares bien expandidos. No se observa derrame pleural ni signos de neumotórax. Linfonodos subcarinales y adyacentes a arteria pulmonar de hasta 14 mms. Corazón de tamaño normal. No hay derrame pericardio. Alambres de estereotomía continuos.
IMPRESIÓN: Signos de lobectomía basal izquierda, correlacionar con antecedentes clínicos. Pequeño foco de relleno alveolar en lóbulo medio. Linfonodos medistinicos mayores de 10 mms., de naturaleza indeterminada.